HALLAZGOS: Tráquea y bronquios permeables. Engrosamiento de la tráquea torácica que alcanza hasta 4 mm, concéntrico, sin calcificaciones y asociado a leve aumento de atenuación del tejido adiposo adyacente y algunos ganglios aumentados de tamaño, paratraqueales, no mayores de 10 mm. Engrosamiento bronquial bilateral y dilatación cilíndrica en los lóbulos inferiores. No se observan imágenes de condensación ni nódulos sospechosos. Pequeñas bandas atelectásicas lineales bibasales mayores a izquierda. Placa pleural izquierda anterior calcificada. No se aprecia derrame pleural. Aorta torácica y arteria pulmonar de calibre conservado. Escasas placas de calcio en la pared aórtica y arterias coronarias. Corazón de tamaño normal. Pericardio sin alteraciones. No se observan adenopatías hiliares o mediastínicas. Esqueleto torácico sin lesiones destructivas o infiltrativas.
IMPRESIÓN DIAGNÓSTICA: Engrosamiento de la pared traqueal de aspecto inflamatorio. Signos inflamatorios bronquiales y leve dilatación bronquial cilíndrica basal bilateral. Aterosclerosis aórtica y coronaria. Se sugiere controlar.